TC DE TÓRAX

HALLAZGOS:
Árbol tráqueo-bronquial principal permeable. Grandes vasos mediastínicos de trayecto y calibre normal. Pequeña calcificación parietal aórtica. Corazón de tamaño normal, sin derrame pericárdico. Pulmones bien insuflados, sin imágenes de condensación. Nódulo de 3 mm en el segmento apical del LSD Nódulo calcificado de 3 mm en el segmento apicoposterior del LSI. No se observa derrame pleural ni neumotórax. No se observa linfonodos mediastínicos aumentados de tamaño.

IMPRESIÓN DIAGNÓSTICA:
Pequeño nódulo sólido del lóbulo superior derecho de naturaleza indeterminada.